Tomografía computada de tórax
Descripción de hallazgos: Árbol traqueobronquial principal permeable. Pulmones adecuadamente insuflados. En el segmento anterior del LSD, se aprecia opacidad focal en vidrio esmerilado, inespecífica. Resto del parénquima pulmonar sin imágenes de condensación ni nódulos. Superficies pleurales y pericardio sin alteraciones. Corazón de tamaño normal. Grandes vasos mediastínicos de trayecto y calibre normales. No se observan linfonodos mediastínicos aumentados de tamaño. Esqueleto torácico sin alteraciones.
Impresión: Foco de opacidad en vidrio esmerilado en el segmento anterior del LSD, inespecífico.